INFORME DE TC DE TÓRAX
HALLAZGOS: Estudio preoperatorio cirugía de revascularización miocárdica, enfermedad severa de tres vasos. Hallazgos Vía aérea principal permeable. No se observa condensaciones ni nódulos de morfología sospechosa. Tampoco derrame pleural. Grandes vasos mediastínicos de calibre conservado. Calcificaciones parietales en el arco aórtico. No se observa placas ateromatosas en la aorta ascendente tubular. Pequeña calcificación en el tronco arterial braquiocefálico derecho. Corazón de tamaño normal, calcificaciones coronarias. No se observa derrame pericárdico. No se identifican adenopatías. Distancia mínima entre el pericardio y la tabla interna del esternón de 12 mm medida a nivel del cuerpo distal. No se observa lesiones óseas infiltrativas. Acuñamiento del cuerpo vertebral L1.
IMPRESIÓN DIAGNÓSTICA: Ateromatosis aortocoronaria. Acuñamiento de L1.